TC de tórax

Descripción de hallazgos:
Derrame pleural de moderada cuantía a derecha. Atelectasia pasiva en el lóbulo inferior derecho, secundario al derrame pleural. Extenso foco de condensación en el lóbulo inferior izquierdo, compatible con neumonia. Opacidades difusas en vidrio esmerilado en ambos pulmones, posiblemente manifestación de distress respiratorio. El árbol traqueo bronquial principal se observa permeable. Asas de alambre en relación a estereotomía media indemnes.